Tomografía computada de tórax

Descripción de hallazgos:
Examen técnicamente adecuado, con buena opacificación de la arteria pulmonar y sus ramas principales. No se observan defectos de llene compatible con trombos. Tronco de la arteria pulmonar aumentado de calibre, mide 24 mm a nivel de la bifurcación, sin cambios. Cámaras cardíacas de tamaño normal, con una relación VD/VI < 1. Grandes vasos mediastínicos de calibre trayecto normales. Ateromatosis cálcica aórtica y de vasos supraaórticos. Adenopatías prevertebral, hiliar derecha y de la cadena mamaria interna derecha, de hasta 17 mm. Leve derrame pleural derecho, asociado a engrosamiento pleural irregular ipsilateral. Árbol traqueobronquial principal permeable. Han aparecido numerosos nódulos de aspecto tumoral bilaterales, de predominio en los lóbulos medio y inferior derecho, de hasta 50 mm de diámetro. Foco de panalización de predominio en lóbulos inferiores, asociado a bronquiectasias y bronquiolectasias por tracción, de similar extensión en estudio previo. Leve enfisema centrilobulillar y paraseptal, sin cambios. No se observan lesiones de aspecto agresivo en el esqueleto torácico.

Impresión:
Examen sin evidencia de tromboembolismo pulmonar ni neumonía. Masas pulmonares bilaterales, de mayor tamaño y números, respecto a estudio previo. Engrosamiento pleural derecho y leve derrame pleural ipsilateral. Adenopatías mediastínicas e hiliares derechas. Enfermedad pulmonar difusa con signos de fibrosis, sin cambios significativos. Enfisema pulmonar, sin cambios. Ateromatosis cálcica aórtica y de vasos supraaórticos.